TC DE TÓRAX
HALLAZGOS: Árbol tráqueo-bronquial principal de calibre normal y permeable. Enfisema paraseptal y centrolobulillar, de predominio en los dos tercios superiores de ambos campos pulmonares. Numerosos nódulos pulmonares (al menos 20) , el mayor de ellos de 5 mm en el segmento basal posterior del lobulo inferior derecho, algunos de aspecto benigno (adosados a la superficie pleural o calcificados) y otros de aspecto indeterminado. Banda de condensación parenquimatosa en el segmento medial del lobulo medio. No hay signos de derrame pleural ni neumotórax. Aorta torácica y troncos supraaórticos de calibre normales. No se identifica linfoadenopatías mediastínicas. Silueta cardíaca de tamaño normal, sin evidencias de derrame pericárdico. En cortes abdominales anteriores se identifica cálculo vesicular.
IMPRESIÓN: Nódulos pulmonares bilaterales de naturaleza indeterminada. Banda de condensación pulmonar del lóbulo medio. Enfisema paraseptal y centro-lobulillar. Colelitiasis.